TOMOGRAFÍA COMPUTADA DE TÓRAX

HALLAZGOS:
Tráquea y bronquios principales permeables. Parénquima pulmonar parcialmente insuflado con atelectasia parcial de lóbulos inferiores y fenómenos hipoventilatorio, que revierte al adquirir en prono. No observo condensación ni nódulos sospechosos. Corazón y vasos mediastínicos de calibre y trayecto normales. Calcificación moderada del arco aórtico y leve de arterias coronarias No hay adenopatías hiliares ni mediastínicas. La superficies pleurales y el pericardio no muestran alteraciones.

IMPRESIÓN DIAGNÓSTICA:
Calcificación aórtica y coronaria.